TC de tórax

Hallazgos:
Estudio con artefacto movimiento. Tráquea y bronquios principales permeables, de calibre normal. No se identifican variaciones significativas en los signos de fibrosis pulmonar conocidos, de predominio en lóbulo medio, língula y segmentos anteriores de lóbulos inferiores. Persiste el enfisema centrolobulillar y paraseptal leves. No han aparecido focos de condensación, derrame pleural ni neumotórax. No se observa linfonodos mediastínicos mayores de 10 mm. Corazón de tamaño normal. Sin derrame pericárdico. Grandes vasos mediastínicos de trayecto y calibre normal. Ateromatosis calcificada aórtica, de vasos supraaórticos y coronarias. Dilatación del esófago torácico de hasta 30 mm, con nivel hidroaéreo. Hipercifosis dorsal sin cambios.

Impresión diagnóstica:
Enfermedad pulmonar difusa con elementos de fibrosis en patrón UIP y enfisema pulmonar leve sin variaciones significativas. Ateromatosis aortocoronaria. Dilatación esofágica